Informe de TC de tórax
Hallazgos: Tráquea y bronquios principales permeables. Los pequeños nódulos pulmonares de aproximadamente 3 mm visualizados en ambos campos han permanecido estables sin variaciones significativas ni aparición de nuevos nódulos. En el mediastino el corazón y los vasos son de calibre y trayecto normal, no hay masas ni adenopatías evidentes. No se evidenció lesiones óseas . No hay derrame pleural ni pericárdico.
Impresión: Control de pequeños nódulos pulmonares, que han permanecido estables.